Informe de TC de tórax

Hallazgos:
Válvula aórtica tricúspide de velos finos no calcificados con apertura sistólica normal. Los diámetros de la raíz aórtica son: Anillo 20 Senos 37 Unión seno tubular 29. La aorta ascendente tubular mide un diámetro de 39 mm. Arco aórtico proximal mide 45 mm, el arco trasverso 39 mm, y el arco distal 29 mm. La aorta descendente torácica proximal tiene un diámetro de 31 mm, existe una dilatación aneurismática que compromete su segmento medio, a partir de 5 cm distal al origen de la subclavia izquierda, hasta 5 cm previo a la unión toracoabdominal. El aneurisma descrito se extiende por una distancia de 14 cm, y alcanza un diámetro total de 75 mm, con una trombosis mural circunferencial de aproximadamente un 60% del lumen, no se reconoce imagen de úlcera penetrante ni hematoma mural. Troncos supraaórticos con secuencia de origen convencional, permeables sin estenosis. Marcada tortuosidad y angulación de la aorta torácica distal al aneurisma. En el segmento abdominal la aorta presenta diámetro de 21 mm a la altura el tronco celíaco, y 20 mm en segmento infra renal, donde presenta mínima dilatación fusiforme. Ejes ilíacos permeables de buen calibre con calcificación parietal. Las principales ramas de la aorta abdominal son permeables, sin estenosis significativas. Arterias coronarias de origen convencional, sin lesiones obstructivas proximales. Vía aérea central permeable, atelectasia parcial compresiva del lóbulo inferior izquierdo. Quistes renales bilaterales corticales de aspecto simple. Divertículos de colon sin evidencia complicación inflamatoria actual.

Impresión diagnóstica:
Aneurisma de la aorta descendente torácica con trombosis mural. Dilatación del arco aórtico proximal. Ateromatosis aortoilíaca.